INFORME DE TC DE TÓRAX
HALLAZGOS: Arbol traqueo bronquial principal permeable. Parénquima pulmonar sin evidencias de nódulos ni masas, tampoco observo compromiso intersticial. En el mediastino no se demuestra adenopatía, aorta y la arteria pulmonar son de calibre normal. Leve derrame pleural izquierdo, sin realce de las hojas pleurales. Estructuras vasculares mediastínicas de calibre normal. Corazón de tamaño normal. No observo alteraciones pericárdicas.
IMPRESIÓN: Leve derrame pleural izquierdo. Resto sin hallazgos de significado patológico.